Tomografía computada de tórax
Hallazgos: Examen técnicamente adecuado, con buena opacificación de la arteria pulmonar y sus ramas. Defecto de llene central de la arteria segmentaria basal posterior del LII y defecto de llene periférico de la arteria principal para los segmentos basales del LID. Tronco de la arteria pulmonar de 30 mm de diámetro. Cámaras cardiacas de tamaño conservado, con relación VD/VI < 1. Grandes vasos mediastínicos sin alteraciones.Ateromatosis aórtica y coronaria. No se observan linfonodos mediastínicos aumentados de tamaño. Leve derrame pleural derecho y minimo derrame pleural izquierdo. Leve derrame pericárdico. Árbol traqueo-bronquial principal permeable. Algunas broquiectasias cilintricas en segmento anterior del LSD, asociado a algunas impactaciones mucosas. Tenues focos de vidrio esmerilado con algunos nódulos centrolobulillares de predominio en LSD. Atelectasias subsegmentarias bilateralaes. Esqueleto torácico sin lesiones. Quistes renales bilaterales
Impresión: Tromboembolismo de aspecto agudo del lóbulo inferior izquierdo. Tromboembolismo de aspecto crónico del lóbulo inferior derecho. Tronco de la arteria pulmonar en tamaño límite de la normalidad. Tenues focos de vidrio esmerilado con nódulos centrolobulillares, puede estar en contexto de enfermedad inflamatoria-infecciosa, de patrón atípico para neumonía por COVID. Leve derrame pleural bilateral y pericáridco. Ateromatosis aórtica y coronaria. Quistes renales bilaterales.